TC de tórax

Hallazgos:
Vía aérea principal permeable. No se observa imágenes de condensación. Enfisema paraseptal y centrolobulillar bilateral. Tenue opacidad en vidrio esmerilado periférica en segmento basal lateral del lóbulo inferior derecho. Pequeños nódulos pulmonares bilaterales menores de 3 mm, sin cambios. No se observa derrame pleural ni neumotórax. Grandes vasos mediastínicos de trayecto conservado, permeables, con placas de ateroma parietales calcificadas aórticas y tronco supraaórticos. Dilatación de la aorta ascendente hasta 3,9 cm. Corazón de tamaño normal. Calcificaciones en arterias coronarias. Linfonodos mediastínicos de tamaño normal. Cambios postquirúrgicos de esófago distal. Reservorio de quimioterapia en pared torácica anterior izquierda, con catéter con extremo en vena cava superior.

Impresión:
Pequeños nódulos pulmonares bilaterales de naturaleza indeterminada, sin cambios. Tenue opacidad en vidrio esmerilado en lóbulo inferior derecho que puede ser de origen inflamatorio. Enfisema pulmonar. Ateromatosis cálcica aórtica, de arterias coronarias y troncos supraaórticos. Dilatación leve aorta ascendente.